HALLAZGOS:
Examen técnicamente limitado por artefacto de movimiento respiratorio. Árbol traqueo-bronquial principal permeable. Pulmones poco insuflados, sin focos de condensación ni nódulos mayores a 6 mm. Bronquiectasia para segmento posterior del lóbulo inferior derecho y bandas atelectásicas subsegmentarias bibasales. No se observa derrame pleural ni pericárdico. Corazón de tamaño normal. Grandes vasos mediastínicos de trayecto y calibre normales. Ateromatosis aórtica, coronaria, de ambas subclavias y tronco braquiocefálico. No se observan linfonodos mediastínicos aumentados de tamaño. Espondilosis dorsal multisegmentaria.

IMPRESIÓN DIAGNÓSTICA:
Bronquiectasias basales derechas. Atelectasias subsegmentarias basales bilaterales. Ateromatosis aórtica, coronaria, subclavia y tronco braquiocefálico.